Hallazgos:
Tráquea y bronquios principales de calibre conservado, permeables, se observa tubo de traqueostomía con extremo distal a 3,7 cm de la carina. Grandes vasos de calibre y trayecto normales. Pulmones adecuadamente insuflados. No se observan imágenes de condensación. Bandas atelectásicas subsegmentarias en segmentos posteriores y basales bilaterales asociados a escasas bronquiectasias por tracción. No se observa derrame pleural ni neumotórax. Catéter venoso con extremo distal en vena subclavia derecha. No se observan linfonodos mediastínicos mayores a 10 mm. Corazón de tamaño normal.

Impresión diagnóstica:
Bandas atelectásicas subsegmentarias bibasales.